INFORME DE TC DE TÓRAX

HALLAZGOS:
Examen técnicamente adecuado, con buena opacificación de la arteria pulmonar y sus ramas. Trombos de aspecto agudo en ramas segmentarias - subsegmentarias del segmento medial del LM, apical y basal anterior del LID, lingular inferior, y basal posterior del LII. Tronco de la arteria pulmonar de calibre aumentado, mide 34 mm. Cámaras cardiacas de tamaño conservado, con relación VD/VI < 1. Aorta de calibre normal. Engrosamiento mural en el cayado aórtico, con calcificaciones dentro y fuera del engrosamiento, sin imágenes hiperdensas intraparietales, sugerentes de trombo mural calcificado. Placas parietales calcificadas en aorta y calcificaciones coronarias. No se observan linfonodos mediastínicos aumentados de tamaño. Superficies pleurales y pericardio sin alteraciones. Árbol traqueo-bronquial principal permeable. Atelectasias subsegmentarias bibasales. Esqueleto torácico sin lesiones traumáticas ni infiltrativas evidentes. Aumento de tamaño de la glándula tiroides. Hernia hiatal con ascenso del fondo gástrico hacia el tórax. Imágenes quísticas hepáticas, la mayor en el lóbulo izquierdo de 78 mm.

IMPRESIÓN DIAGNÓSTICA:
Tromboembolismo pulmonar agudo bilateral, de ramas segmentarias y subsegmentarias, sin signos de sobrecarga ventricular derecha. Dilatación del tronco de la arteria pulmonar, posiblemente reflejando hipertensión pulmonar. Imagen sugerente de trombo mural calcificado en el cayado aórtico. Ateromatosis aortocoronaria. Hernia hiatal con ascenso del fondo gástrico hacia el tórax. Quistes hepáticos. Bocio.